Hallazgos: Las lesiones pulmonares visibles sólidas y en vidrio esmerilado distribuidas difusamente en el parénquima pulmonar no presentan variación al comparar con estudio previo. Superficies pleurales normales. Grandes vasos de configuración normal. La aorta ascendente mide 25 mm., la descendente 23 mm. y la arteria pulmonar principal 30 mm. Corazón de tamaño normal. Linfonodos mediastínicos normales.
Impresión: Examen sin cambios al comparar con estudio anterior.